Tomografía computada de tórax
Hallazgos: Arbol traquebronquial principal permeable. Las estructuras vasculares mediastínicas no presentan alteraciones. Cámaras cardíacas de tamaño normal. No se observa derrame pericárdico. No se observan linfonodos mediastínicos aumentados de tamaño. En la base del hemitórax derecho se observa una masa de 6.3 cm de diámetro en el eje mayor con base de implantación pleural, la que se impregna con el medio de contraste en forma relativamente homogénea, en mayor medida en las adquisiciones tardías. No presenta calcificaciones en su espesor. No se observa signos de invasión de la pared torácica. No se observa lesión lítica en la costilla adyacente a la lesión antes descrita.
Impresión diagnóstica: Las características de la imagen descrita son compatibles con un tumor fibroso pleural.